Tomografía computada de tórax

Antecedentes clínicos:
Sepsis de foco desconocido, probable foco renal en relación a laminectomía izquierda el 27 de noviembre, compromiso de conciencia. Compara con tomografía de tórax del 30 de noviembre de 2018.

Hallazgos:
Vía aérea principal permeable. Persiste sin cambios el compromiso micronodular aleatorio tipo miliar pulmonar bilateral. Ha disminuido el engrosamiento septal. No han aparecido focos de condensación. Leve derrame pleural izquierdo, de similar cuantía. Bandas atelectásico-cicatriciales en el lóbulo inferior izquierdo. Corazón y vasos del mediastino sin cambios. También persisten las adenopatías subcarinales e hiliares izquierdas de centro hipodenso, sin variaciones. Pequeña hernia hiatal por deslizamiento. Aún es visible la colección hipodensa intramuscular subescapular derecha. Tampoco hay cambios en las lesiones osteolíticas torácicas descritas previamente..